INFORME DE TC DE TÓRAX
HALLAZGOS: Tráquea y bronquios principales permeables. Condensación y atelectasia parcial de los lóbulos inferiores. Leve derrame pleural derecho y moderado a izquierda. No se observa neumotórax. Vasos mediastínicos de trayecto y calibre normales. Corazón de tamaño normal. Moderado derrame pericárdico asociado a realce del pericardio, tras la administración de medio de contraste. Linfonodos cervicales inferiores y mediastínicos bilaterales de hasta 13 mm.
IMPRESIÓN DIAGNÓSTICA: Leve derrame pleural derecho y moderado a izquierda, asociado a condensación atelectásica de los lóbulos inferiores. Hallazgos sugerentes de pericarditis. Adenopatías mediastínicas.